Hallazgos: Vía aérea principal permeable. Pequeña opacidad parenquimatosa en vidrio esmerilado periférica en el lóbulo inferior derecho. Leve neumotórax bilateral asociado a leve derrame pleural, ambos de menor cuantía que en examen previo. Grandes vasos mediastínicos de trayecto y calibre conservados, con extensas placas de ateroma calcificadas parietales aórticas y de tronco supraaórticos. Corazón aumentado de tamaño con clips de cirugía de revascularización miocárdica. Calcificaciones en arterias coronarias. No se observan linfonodos mediastínicos mayores de 10 mm. Suturas metálicas de estereotomía continuas. Fracturas de los arcos costales posteriores izquierdos del segundo al sexto, sin desplazamiento significativo.
Impresión: Leve hidroneumotórax bilateral, en disminucion. Opacidad parenquimatosa en vidrio esmerilado pulmonar basal derecha, que pudiera corresponder a foco hemorrágico. Ateromatosis cálcica aórtica, de troncos supraaórticos y de arterias coronarias. Cardiomegalia. Fracturas costales posteriores izquierdas, sin desplazamiento significativo.